TOMOGRAFÍA COMPUTADA DE TÓRAX
DESCRIPCIÓN DE HALLAZGOS: Árbol traqueo-bronquial principal permeable. Focos de condensación parcheados y opacidades en vidrio esmerilado en lóbulo superior e inferior izquierdos y lóbulo inferior derecho, de predominio en lóbulo inferior izquierdo. Atelectasias subsegmentarias basales derechas y densidades lineales periféricas pulmonares bilaterales. No se observa nódulos sospechosos. Derrame pleural laminar izquierdo. Corazón de tamaño normal. Calcificaciones en arterias coronarias. Grandes vasos mediastínicos de trayecto y calibre normales. No se observa linfonodos mediastínicos aumentados de tamaño. Esqueleto torácico sin lesiones traumáticas ni infiltrativas evidentes.
IMPRESIÓN: Focos de condensación multifocales de aspecto inflamatorio - infeccioso. Derrame pleural laminar izquierdo. Ateromatosis coronaria.